Hallazgos:
Tráquea y bronquios fuentes permeables. Disminución de calibre del bronquio fuente y de los bronquios para lóbulo inferior a derecha. Atelectasia pasiva completa del lóbulo inferior derecho y de gran parte del lóbulo medio y lóbulo superior derecho. Campo pulmonar izquierdo sin alteraciones significativas. Extenso derrame pleural derecho, engrosamiento irregular hacia el seno costofrenico. Leve desviación de las estructuras de la línea media hacia la izquierda y aplanamiento del hemidiafragma derecho. Material lineal redioopaco en la periferia del pulmón derecho, compatible con material de pleurodesis. No se observa derrame pleural ni engrosamientos pleurales izquierda. No se observa neumotórax. Grandes vasos mediastìnicos permeables. Corazón de tamaño normal. Extensas calcificaciones en arterias coronarias. Moderado derrame pericárdico, de mayor cuantía que en examen previo. Linfonodos mediastínicos de tamaño normal.

Impresión diagnóstica:
Severo derrame pleural derecho de similar cuantía que en examen previo, con material de pleurodesis. Atelectasia del lóbulo inferior derecho, parte del lóbulo medio y lóbulo superior. Derrame pericárdico moderado, de mayor cuantía. Ateromatosis cálcica de arterias coronarias.